TC de tórax

Antecedentes clínicos:
Obs TEP, Obs íleo. Nefrectomía radical derecha hace 3 días. Se cuenta con examen de abril de 2017.

Descripción de hallazgos:
Adecuado contraste de la arteria pulmonar y sus ramas principales. No se observa defectos de llene sugerentes de trombos. Tronco arterial pulmonar de calibre normal. Aorta de calibre normal, con placas de ateroma parietales parcialmente calcificadas. Corazón aumentado de tamaño levemente a expensas de la aurícula izquierda. No se observa derrame pericárdico. No se observa linfonodos mediastínicos mayores de 10 mm. Leve derrame pleural bilateral. Vía aérea principal permeable. Enfermedad pulmonar difusa caracterizada por bronquiectasias y bronquiolectasias por tracción y panalización de predominio periférico, descrita en examen previo, a la que se han agregado focos de vidrio esmerilado y condensación extensos peribroncovasculares, principalmente en los lóbulos superiores. Mínimo neumomediastino. Esqueleto torácico sin lesiones de tipo infiltrativo.

Impresión diagnóstica:
Sin evidencias de tromboembolismo pulmonar. Enfermedad pulmonar difusa con fibrosis, con condensaciones y vidrio esmerilado sobreagregados, que pueden corresponder a compromiso inflamatorio o a exacerbación. Leve derrame pleural bilateral. Cardiomegalia leve. Mínimo neumomediastino Ateromatosis aórtica.